Descripción de hallazgos: Se obtuvo representación adecuada del territorio arterial pulmonar con inyección de contraste endovenoso. Tronco de la arteria pulmonar de calibre normal. No observo defectos de llene compatible con trombos. Corazón de tamaño normal. Múltiples atelectasias subsegmentarias en ambas bases pulmonares. Ateromatosis parcialmente calcificada de la aorta descendente.
Impresión: Sin evidencias de tromboembolismo. Ateromatosis de la aorta torácica. Atelectasias bibasales.